Informe de TC de tórax
Antecedentes: Cáncer de vejiga. No se cuenta con exámenes previos.
Descripción de hallazgos: Vía aérea principal permeable, con algunas secreciones en el lumen de la tráquea. Leve enfisema pulmonar de predominio paraseptal. No se observa focos de condensación. Pequeño nódulo de 3 mm en el segmento anterior del lóbulo superior derecho (imagen 165). No se observa derrame pleural. Grandes vasos mediastínicos permeables y de calibre normal, con algunas placas de ateroma calcificadas parietales en la aorta. Corazón de tamaño normal. Calcificaciones en arterias coronarias. No se observa derrame pericárdico. No se observa adenopatías mediastínicas, hiliares ni axilares. Pequeña hernia hiatal por deslizamiento. Glándula tiroides levemente aumentada de tamaño, con pequeños nódulos hipodensos. No se observa lesiones óseas infiltrativas.
Impresión: Pequeño nódulo pulmonar de lóbulo superior derecho, de naturaleza indeterminada. Leve enfisema pulmonar. Ateromatosis aortocoronaria. Pequeña hernia hiatal.